DESCRIPCIÓN DE HALLAZGOS:
Tráquea y bronquios principales de calibre conservado, permeables. Calcificaciones de los anillos traqueales y bronquiales. Grandes vasos mediastínicos de calibre y trayecto normales. Ateromatosis cálcica de arteria aorta y arterias coronarias. Pulmones adecuadamente insuflados. Se observan múltiples áreas parchadas de vidrio esmerilado, engrosamiento intersticial de tipo reticular, escasas bronquiectasias bilaterales, con predominio periférico. Se observan dos nódulos sólidos en el segmento ápico posterior del lóbulo superior izquierdo de 4 y 2 mm. Corazón de tamaño normal. Se observan calcificaciones a nivel de los planos valvulares aórticos y mitral. No se observan adenopatías mediastínicas mayores a 10 mm. En los segmentos visibles del abdomen se observa un hígado de bordes nodulares con un aumento relativo de tamaño del lóbulo hepático izquierdo y lóbulo caudado. También se observan imágenes redondeadas hipodensas en ambos riñones de hasta 3.5 cm. Escasos divertículos en colon.

IMPRESIÓN DIAGNÓSTICA:
Enfermedad pulmonar intersticial difusa con algunos elementos de fibrosis sin característica de UIP, considerar como diagnóstico diferencial una NSIP fibrosa y neumonitis por hipersensibilidad. Nódulos pulmonares izquierdos de naturaleza indeterminada. Ateromatosis cálcica de aorta y arterias coronarias. Calcificaciones de los planos valvulares aórtico y mitral. Signos de daño hepático crónico. Imágenes nodulares en riñones que podrían corresponder a quistes.